Tomografía computada de tórax

Hallazgos:
Examen técnicamente adecuado, con buena opacificación de la arteria pulmonar y sus ramas. No se observan defectos de llene en el árbol arterial pulmonar compatibles con trombos. Tronco de la arteria pulmonar de 24 mm de diámetro, dentro del rango normal, pero mayor que el de la aorta, sin cambios respecto estudio anterior. Corazón de tamaño normal, con relación Vi/VD mayor a 1. No se observa derrame pericárdico ni pleural. Aorta de calibre normal. Como variante anatómica se observa vena cava superior izquierda persistente que drena en la aurícula derecha. No se observan linfonodos mediastínicos ni hiliares aumentados de tamaño. Árbol traqueo-bronquial principal permeable. Pulmones con densidades reticulares, de distribución periférica y predominio basal, asociado a bronquiectasias y bronquielectasias por tracción, ya presentes en estudio anterior, sin cambios. Foco de condensación que compromete el segmento basal posterior izquierdo y parte del basal lateral y del basal ántero-medial del mismo lado. Esqueleto torácico sin lesiones.

Impresión:
Examen sin evidencia de tromboembolismo pulmonar. Focos de condensación en el lóbulo inferior izquierdo. Enfermedad pulmonar intersticial difusa con elementos de fibrosis, sin cambios respecto estudio previo. Signos de hipertensión pulmonar, sin cambios. Vena cava superior izquierda persistente con ausencia de vena cava superior.